TC DE TÓRAX
HALLAZGOS: Tráquea y bronquios principales permeables de calibre normal. Leve disminución de volumen del lóbulo superior derecho. No se observan nódulos ni focos de condensación o signos de enfermedad intersticial. En el mediastino los grandes vasos presentan configuración y calibre conservado. No se observan linfonodos mediastínicos aumentados de tamaño.
IMPRESIÓN: Examen sin hallazgos significativos.